Informe de TC de tórax

Descripción de hallazgos:
Árbol tráqueo-bronquial principal permeable. Nódulo pulmonar del segmento medial del lóbulo medio paracardíaco de 12 mm (imagen 154), con intenso realce tras la administración de medio de contraste, adyacente a un clip metálico mediastínico. No se observa nódulos mayores de 4 mm. Atelectasia subsegmentaria basal lateral del lóbulo inferior izquierdo. No se observa focos de condensación. No se observa derrame pleural ni neumotórax. Corazón de tamaño normal. No se observa derrame pericárdico. Signos de cirugía de revascularización miocárdica. Grandes vasos mediastínicos de trayecto y calibre normales. Ateromatosis aorto-coronaria y en el origen de los vasos supraaórticos No se observa linfonodos mediastínicos o hiliares aumentados de tamaño. Esófago con contenido líquido secundario a engrosamiento parietal obstructivo del estómago, visible en tomografía de abdomen. Esqueleto torácico sin evidencias de lesión ósea destructiva. Suturas de esternotomía indemnes.

Impresión diagnóstica:
Estudio sin evidencia de compromiso secundario. Opacidad nodular del lóbulo medio, de aspecto no agresivo, posiblemente residual postquirúrgico. Ateromatosis aorto-coronaria y de vasos supraaórticos.